Tomografía computada de tórax
Descripción de hallazgos: Examen técnicamente adecuado con suficiente nivel de contraste a nivel del tronco de la arteria pulmonar y sus principales ramas No se observan defectos de llenado dentro de la arteria pulmonar y en sus ramas sugerentes de trombos. Corazón de tamaño globalmente aumentado. Placas calcificadas coronarias. Resto de grandes vasos mediastínicos de calibre y trayecto conservado. Placas calcificadas aórticas periféricas. Superficie pericárdica sin alteraciones. La superficie pleural impresiona engrosada en forma bilateral en su aspecto posterior y lateral, con tejido de densidad cercano a la grasa. Mínimo derrame pleural bilateral laminar. No se observan linfonodos mediastínicos mayores de 10 mm de diámetro menor. Árbol traqueobronquial principal permeable. Engrosamiento de los septos interlobulillares, sugerente de signos de congestión. Escasas bronquiectasias por tracción en lóbulo superior derecho. Porciones visibles del hígado, de bordes nodulares compatible con signos de daño hepático crónico. Bazo aumentado de tamaño, mide hasta 132 mm.
Impresión: Examen sin evidencia de tromboembolismo pulmonar. Cardiomegalia. Leves signos de congestión pulmonar asociado a mínimo derrame pleural bilateral. Escasas bronquiectasias por tracción en lóbulo superior derecho. Signos de daño hepático crónico asociado a esplenomegalia.